Informe de TC de tórax

Hallazgos:
Árbol traqueo-bronquial principal permeable. Tubo endotraqueal bien situado. Disminución de volumen del LID, asociado a condensación de los segmentos basal posterior y basal lateral. Pequeño foco de condensación en el lóbulo medio, asociado a atelectasias subsegmentarias. Atelectasias subsegmentarias en el LII. Nódulo pulmonar calcificado de 3 mm en el segmento posterior del LSD. Leve derrame pleural bilateral. Corazón de tamaño normal. Grandes vasos mediastínicos de trayecto y calibre normales. Ateromatosis cálcica aórtica y de arterias coronarias. Catéter venoso central yugular derecho con su extremo en vena cava superior. Adenopatía paratraqueal inferior derecha de 13 mm y subcarinales de hasta 18 mm, Nódulos tiroideos calcificados. Sonda enteral avanzada al estómago. Esqueleto torácico sin alteraciones significativas.

Impresión:
Foco de condensación del LID y otro menor en el lóbulo medio. Disminución de volumen del LID. Leve derrame pleural bilateral. Nódulo pulmonar derecho calcificado, de aspecto benigno. Ateromatosis cálcica aórtica y de arterias coronarias. Nódulos tiroideos calcificados.